Tomografía computada de tórax
Hallazgos: Válvula aórtica de morfología bicúspide, con dos valvas y leve calcificación. Sievers tipo 0. Dilatación de la raíz, aorta ascendente y arco aórtico aumentados de calibre. Las medidas aproximadas son: Anillo 24 x 27 mm, porción sinusal 30 x 43 mm, unión seno tubular 34 x 38 mm, aorta ascendente a 5 cm de la unión seno tubular 51 x 53 mm (calibre máximo), aorta ascendente distal 50 x 49 mm, arco aórtico 35 x 35 mm, aorta torácica descendente proximal 41 x 39 (calibre máximo de segmento comprometido), en tercio medio, 30 x 30 mm y en tercio distal 28 x 28 mm. Aorta a nivel del diafragma mide 30 mm. Imagen de disección que abarca desde la aorta torácica descendente, con origen del flap inmediatamente distal a la emergencia de la arteria subclavia izquierda, extendiéndose hacía la aorta abdominal y vasos ilíacos. El lumen falso se encuentra parcialmente trombosado en su porción más proximal, observándose comunicado al lumen verdadero en este segmento, lo cual puede corresponder al sitio de entrada primario. El lumen verdadero se observa permeable en toda su extensión, dando origen a las principales ramas de la aorta abdominal. Saliente de perfil hacia el aspecto anterior del istmo aórtico, que corresponde a remanente del ductus arterioso, no permeable. Adecuada emergencia de arterias coronarias, que nacen de distintos senos coronarios. Vasos supraaórticos permeables y de calibre normal, sin imágenes a categóricas de disección. En particular en relación al tercio medio de la subclavia izquierda se observan una imagen lineal hipodensa endovascular que impresiona corresponder a artefacto de flujo más que a disección. Como variante anatómica, la carótida común izquierda nace del tronco braquiocefálico derecho y la arteria vertebral izquierda nace del arco aórtico. El tronco de la arteria pulmonar mide 23 mm de diámetro. Corazón de tamaño normal. Pericardio fino, sin derrame. Leve derrame pleural izquierdo, de densidad líquida, sin signos de loculación. No se identifican adenopatías en el mediastino. Árbol traqueobronquial principal permeable. No se observan focos de condensación ni nódulos pulmonares mayores 5 mm. Bandas atelectásicas subsegmentarias en la base pulmonar izquierda. Esqueleto óseo torácico sin lesiones de aspecto agresivo.
Impresión: Aorta bicúspide. Sievers 0. Dilatación aneurismática de la raíz y aorta ascendente. Disección de la aorta torácica - abdominal tipo B de Stanford, con diámetro máximo del segmento torácico comprometido de 39 mm. Leve derrame pleural izquierdo.